Tomografía computada de tórax

Descripción de hallazgos:
Árbol tráqueo-bronquial principal permeable. Grandes vasos mediastínicos de trayecto y calibre normal. Calcificaciones parietales del arco áortico, calcificación de arteria coronaria izquierda. Pulmones bien insuflados, sin imágenes de condensación. Pequeñas bandas de aspecto atelectasico basales bilaterales. El foco de opacidades en árbol en brote del LSD ya no es visible. Nódulo de 2,6 mm ubicado en segmento lateral del lóbulo inferior izquierdo, sin cambios con respecto a estudio previo. No se identifican nuevos nódulos. No se observa derrame pleural. No se observa linfonodos mediastínicos aumentados de tamaño. Corazón de tamaño normal. En región paratraqueal superior derecha se observa nódulo de 2 cm de eje mayor sin cambios significativos con respecto a examen previo. Cambios de aspecto degenerativos en columna dorsal.

Impresión diagnóstica:
Pequeño nódulo pulmonar izquierdo de naturaleza indeterminada sin cambios con respecto a estudio previo. Nódulo paratraqueal derecho alto sin cambios con respecto a estudio previo. Ateromatosis aortica y de arteria coronaria izquierda.